Hallazgos:
Árbol traqueo-bronquial principal permeable. Con una pequeña imagen nodular traqueal de 4mm en su porción intratorácica, sin cambios respecto a estudio previo. Pulmones adecuadamente insuflados, sin imágenes de condensación. Se ha hecho evidentes múltiples nódulos sólidos bilaterales, el mayor de ellos mide 13 mm en el segmento basal anterior derecho (imagen 113). Superficies pleurales y pericardio sin alteraciones. Corazón de tamaño normal. Grandes vasos mediastínicos de trayecto y calibre normales. El tronco de la arteria pulmonar mide 28mm de diámetro. No se observan linfonodos mediastínicos aumentados de tamaño. Pequeñas imágenes nodulares escleróticas de 2 y 4mm en los cuerpos vertebrales de T 7y T8. , ambas de aspecto no agresivo.

Impresión:
Nódulos pulmonares bilaterales compatibles con implantes secundarios. Resto de examen sin cambios significativos.